TC DE TÓRAX
HALLAZGOS: Traquea y sistema bronquial derecho permeable. Secreciones en la traquea. Ocupación por secreciones de bronquio izquierdo principal con atelectasia completa del lóbulo inferior izquierdo y parcial del lóbulo superior. Grandes vasos mediastínicos de trayecto y calibre normal. Calcificaciones parietales aórticas. Bandas atelectásicas basales derechas. Derrame pleural leve bilateral. Tubo de drenaje en aspecto posterior de la cavidad pleural izquierda, bien posicionado. Neumotórax laminar izquierdo y escasa cantidad de aire en relación al derrame. Escasos linfonodos mediastínicos, el mayor, paratraqueal inferior izquierdo de 7mm en eje corto. Corazón de tamaño normal. Sonda enteral visible hasta estómago. Fracturas costales bilaterales con signos de consolidación en evolución. Barra de fijación y tornillos transpediculares en T11 y T12.
IMPRESIÓN: Atelectasia-condensación izquierda con ocupación por secreciones del bronquio lobar. Leve neumotórax residual izquierdo. Leve derrame pleural bilateral. Fracturas costales múltiples.